TC DE TÓRAX
DESCRIPCIÓN DE HALLAZGOS: Tras la inyección del medio de contraste, se logra adecuada opacificación de las arterias pulmonares y sus ramas. No se observa oclusión ni defecto de llenado de las arterias pulmonares y sus ramas. Arteria pulmonar de 1.85 cms de diámetro. Corazón de tamaño normal, con relación VI/VD menor a 1. Resto de grandes vasos mediastínicos de trayecto y calibre normal. Árbol tráqueo-bronquial principal permeable. Derrame pleural bilateral, que a derecha alcanza moderada cuantía. Atelectasia pasiva del lóbulo inferior derecho. No se observa linfonodos mediastínicos aumentados de tamaño.
IMPRESIÓN: Examen negativo para TEP actual. Derrame pleural bilateral, mayor a derecha. Atelectasia pasiva del lóbulo inferior derecho.